INFORME DE TC DE TÓRAX
DESCRIPCIÓN DE HALLAZGOS: Arbol tráqueo bronquial principal permeable. Disminución de volumen del lóbulo inferior derecho. En los segmentos basal posterior y basal lateral de éste se observa un foco de condensación. Tenues densidades centrolobulillares en el segmento apicoposterior del LSI. No se observan nódulos. Superficies pleurales y pericardio sin alteraciones. Corazón de tamaño normal. Grandes vasos mediastínicos de trayecto y calibre normales. No se observan linfonodos mediastínicos aumentados de tamaño. Esqueleto torácico sin lesiones traumáticas ni infiltrativas evidentes.
IMPRESIÓN DIAGNÓSTICA: Condensación en segmentos basales posterior y lateral del lóbulo inferior derecho compatible con un foco de neumonía. Opacidades centrolobulillares en el LSI, posiblemente por bronquiolitis infecciosa.